Informe de TC de tórax
Descripción de hallazgos: Se obtiene adecuado contraste del tronco pulmonar, el cual presenta un calibre aumentado de hasta 31 mm previo a su bifurcación. No se identifican defectos de llene, así como tampoco en sus ramas principales ni segmentarias Corazón de adecuado tamaño, en especial la relación ventrículo derecho-ventrículo izquierdo es menor a 1. Calcificación de las arterias coronarias. Aorta de trayecto y calibre habitual, presenta algunas placas de ateroma cálcico. No se observan linfonodos mediastínicos ni hiliares aumentados de tamaño. No se observan focos de condensación parenquimatosos, derrame pleural ni neumotórax. Quiste de pared fina de 12 mm., ubicado en la base pulmonar derecha. Como hallazgo adicional, en la vesícula se observa una imagen de densidad cálcica, de 20 mm, compatible con un cálculo.
Impresión: Examen negativo para TEP. Ateromatosis en las arterias coronarias y aorta torácica. Como hallazgo incidental se identifica colelitiasis.